TC DE TÓRAX
HALLAZGOS: Examen técnicamente adecuado, con buena opacificación de la arteria pulmonar y sus ramas. Se observa efecto de llene central en la rama de la arteria pulmonar para los segmentos apical derecho, posterior derecho y ápico-posterior izquierdo. Tronco de la arteria pulmonar de 28 mm de diámetro. Corazón de tamaño conservado, con relación VD/VI < 1. Prótesis valvular aórtica y pequeña cantidad de líquido periprotésico y pericárdico con burbujas aisladas. También se aprecia realce pericárdico con el medio de contraste. Se identifican algunas burbujas en la orejuela de la aurícula derecha. En el mediastino anterior, en relación a la esternotomía, se observa colección hidroaérea con contenido hemático, de aproximadamente 55 x 36 por 170 mm de diámetro transverso, anteroposterior y longitudinal. La colección contacta el diafragma y se comunica con el pericardio. Ateromatosis calcificada coronaria y aórtica. Electrodos epipericárdicos. Alambres de esternotomía continuos, sin fracturas y bien alineados. Grandes vasos mediastínicos y trayecto normal. No se observan linfonodos mediastínicos aumentados de tamaño. Leve derrame pleural bilateral, de mayor cuantía izquierda. Tráquea y bronquios principales permeables. No se observa imágenes de condensación ni nódulos mayores de 5 mm. Atelectasias subsegmentarias en lóbulo medio, língula y lóbulo inferior derecho y segmentarias en lóbulo inferior izquierdo. Esqueleto torácico sin lesiones de aspecto agresivo. Enfisema subcutáneo y aumento de atenuación del tejido adiposo preesternal.
IMPRESIÓN: Tromboembolismo pulmonar agudo en ramas segmentarias de ambos lóbulos superiores, sin signos de sobrecarga derecha. Colección hidroaérea en el mediastino anterior, de aspecto inflamatorio, comunicada con el pericardio. Leve derrame y realce pericárdico, de aspecto inflamatorio, pudiese estar en contexto postquirúrgico. Leve derrame pleural bilateral.